INFORME DE TC DE TÓRAX

HALLAZGOS:
Vía aérea principal permeable, con leve engrosamiento de las paredes bronquiales. No se observa focos de condensación ni nódulos pulmonares mayores de 4 mm. Atelectasias subsegmentarias bibasales. Grandes vasos mediastínicos de calibre normal, con calcificaciones parietales aórticas. Corazón de tamaño normal. Linfonodos mediastínicos de tamaño normal. Esqueleto torácico sin lesiones destructivas

IMPRESIÓN:
Sin evidencias de diseminación secundaria. Ateromatosis aórtica.